TOMOGRAFÍA COMPUTADA DE TÓRAX

DESCRIPCIÓN DE HALLAZGOS:
Árbol traqueo bronquial principal permeable. Estructuras vasculares mediastínicas sin alteraciones. No se observan linfonodos mediastínicos aumentados de tamaño. Nódulo de 3.5 mm de diámetro en el segmento lateral del lóbulo medio. Nódulo de 2 mm de diámetro en el mismo segmento. Nódulo periférico de 4 mm de diámetro en el segmento medial del lóbulo medio. Nódulo de 4.5 mm de diámetro en el segmento basal antero medial del lóbulo inferior izquierdo. No se observa derrame pleural. Cámaras cardíacas de tamaño normal.

IMPRESIÓN DIAGNÓSTICA:
Pequeños nódulos pulmonares de naturaleza indeterminada.